TOMOGRAFÍA COMPUTADA DE TÓRAX
HALLAZGOS: Examen técnicamente adecuado, con buena opacificación de la arteria pulmonar y sus ramas. No se observan defectos de llene en el árbol arterial pulmonar compatibles con trombos. Tronco de la arteria pulmonar de 25 mm de diámetro. Cámaras cardiacas de tamaño conservado, con relación VD/VI < 1. Grandes vasos mediastínicos sin alteraciones. No se observan linfonodos mediastínicos aumentados de tamaño. Superficies pleurales y pericardio sin alteraciones. Árbol traqueo-bronquial principal permeable. Extensos focos de vidrio esmerilado que comprometen todos los lóbulos pulmonares. Áreas de condensación en posición de declive de lóbulos superiores e inferiores. Engrosamiento septal liso apical bilateral. Esqueleto torácico sin lesiones destructivas evidentes. Cambios degenerativos multisegmentarios.
IMPRESIÓN: Examen sin evidencias de tromboembolismo pulmonar. Hallazgos descritos son altamente sugerentes de neumonía por covid-19. Engrosamiento septal liso apical bilateral como signo sugerente de edema pulmonar.